TC DE TÓRAX
HALLAZGOS: Tráquea y bronquios principales permeables, de calibre normal. No se observan imágenes de condensación. No se observan nódulos pulmonares mayores de 3 mm. Grandes vasos de trayecto normal. La aorta ascendente mide 29 mm y la descendente 24 mm. El tronco de la arteria pulmonar mide 26 mm. Ha regresado casi completamente el derrame pericárdico y el aparente engrosamiento periaórtico. Corazón de tamaño normal. Linfonodos mediastínicos e hiliares de tamaño normal.
IMPRESIÓN DIAGNÓSTICA: Regresión de la condensación y derrame pericárdico observado en examen previo.